HALLAZGOS:
No se identifica signos de hematoma mural aórtico agudo. Aorta toráxica, troncos arteriales supra aorticos y arteria pulmonar de calibre normales y permeables. No se observa flap de disección. Se logra adecuado contraste a nivel de arteria pulmonar y sus ramas segmentarias.No se identifican defectos de llene endoluminales compatibles con trombos.Arteria pulmonar de calibre normal, mide hasta 22 mm de diámetro máximo. La relación ventrículo derecho - ventrículo izquierdo es menor a 1 y no se observa desviación del tabique interventricular hacia la izquierda. Corazón de tamaño normal, sin derrame pericardico. Árbol tráqueo-bronquial principal de calibre normal y permeable. Pulmones bien insuflados, sin condensación. Pequeña opacidad nodular, parcialmente definida, de 12mm en el segmento superior del lóbulo inferior derechjo, no calcificada. Nódulo menor de 3 mm en el segmento anterior del lóbulo superior derecho. No hay derrame pleural ni neumotórax. No se observa linfonodos mediastínicos mayores a 10 mm. Nódulo tiroideo izquierdo, que realza intensamente tras la administración de contraste.

IMPRESIÓN DIAGNÓSTICA:
Nódulos pulmonares derechos de naturaleza indeterminada. Nódulo tiroideo izquierdo que se sugiere estudiar en forma dirigida.